TC de tórax
Hallazgos: Árbol traqueo-bronquial principal permeable. Engrosamiento bronquial difuso. Bronquiectasias cilíndricas y varicosas principalmente en el LID y LM, con abundantes tapones mucosos. Opacidades parcheadas bilaterales en vidrio esmerilado, de mayor magnitud en el lóbulo inferior izquierdo. Bandas densas en base derecha y língula, que determinan bronquiolectasias por tracción. Engrosamientos pleuropulmonares en ambos lobulos superiores. Bula apical derecha de 20 mm. Superficies pleurales y pericardio sin alteraciones. Corazón de tamaño normal. Ateromatosis cálcica aórtica y coronaria. Grandes vasos mediastínicos de trayecto y calibre normales. Adenopatía hiliar derecha de 10 mm. No se observan linfonodos mediastínicos aumentados de tamaño. Lindfonodo parcialmente calcificado paratraqueal inferior derecho. Nódulos tiroideos bilaterales, el mayor de ellos a izquierda mide 11 mm. Esqueleto torácico sin lesiones. Colelitiasis. Dilatación de la vía biliar extrahepática y del conducto de Wirsung, sin un factor obstructivo evidente. Lesión focal hepátca de 8 mm en el segmento VIII, hiperdensa en fase arterial.
Impresión: Opacidades en vidrio esmerilado, probablemente en contexto de cuadro infeccioso en resolución. Bronquiectasias con signos inflamatorios. Bula apical derecha. Ateromatosis aórtica y coronaria. Nódulos tiroideos bilaterales. Colelitiasis. Lesión focal hepática, no caracterizable en este estudio.